Informe de TC de tórax
Hallazgos: Árbol tráqueo-bronquial principal permeable. Se identifican defectos de llene endoluminales compatibles con trombos en la arteria pulmonar de los segmentos inferiores del pulmón izquierdo y en la arteria pulmonar de los segmentos anterior, apical y posterior del lobulo superior derecho. Arteria pulmonar aumentada de calibre, mide hasta 31 mm de diámetro. La relación ventrículo derecho - ventrículo izquierdo es menor a 1 y no se observa desviación del tabique interventricular hacia la izquierda. Corazón de tamaño normal, sin derrame pericardico. Defecto de llene en aurícula derecha, con extensión a cava inferior. Aorta toráxica y troncos arteriales supra aorticos de calibre normales y permeables. Pulmones bien insuflados, sin signos de derrame pleural ni neumotórax. Quiste de 16 mm en segmento anterior del LSI. Nódulo calcificado de 6 mm en segmento anterior del LII. Nódulo calcificado en 5 mm en segmento posterior del LSD Nódulo calcico con área de fibrosis periferia de 4 mm en segmento posterior del LID Bandas atelectasicas bibasales de hasta 10 mm. No se observa linfonodos mediastínicos mayores a 10 mm Incidentalmente se identifica una masa en lóbulo hepático derecho que mide 10 x 8 cm que infiltra vena caca inferior, vena hepática derecha y se extiende a través de vena cava hasta aurícula derecha.
Impresión diagnóstica: Hallazgos compatibles con tromboembolismo pulmonar Pequeños nódulos pulmonares de aspecto indeterminado. Masa hepática de aspecto neoplásico.